HALLAZGOS: La opacidad nodular visible en tomografía previa ya no se observa. No han aparecido nódulo pulmonares. No se observan focos de condensación ni signos de compromiso intersticial. En el mediastino los grandes vasos presentan configuración y calibre normal. No se observan linfonodos hiliares o mediastínicos aumentados de tamaño. Corazón de aspecto tomográfico normal. Secreciones en el lumen traqueal.
IMPRESIÓN: Examen sin hallazgos significativos.